TC de tórax
Descripción de hallazgos: Árbol traqueo-bronquial principal permeable. Algunas atelectasias subsegmentarias bibasales por decúbito, sin imágenes de condensación ni nódulos. Superficies pleurales y pericardio sin alteraciones. Corazón de tamaño normal. Grandes vasos mediastínicos de trayecto y calibre normales. No se observan linfonodos mediastínicos aumentados de tamaño. Rasgo de fractura oblicuo incompleto del arco costal anterior de la segunda, tercera, cuarta y quinta costilla izquierda. Rasgo de fractura con signos de consolidación del arco costal anterior de la sexta costilla izquierda. Fractura conminuta de la clavícula izquierda con desplazamiento hacia posterior del fragmento lateral.
Impresión: Fracturas costales recientes y antiguas izquierdas. Fractura conminuta de la clavícula izquierda con desplazamiento hacia posterior del fragmento lateral.